Tomografía computada de tórax

Antecedentes clínicos:
TVP extensa.

Descripción de hallazgos:
Adecuada opacificación de la arteria pulmonar y sus ramas principales, identificando numerosos defectos de llene en ramas para lóbulo superior derecho extendiéndose a todos sus segmentos, en segmento lateral del lóbulo medio, en la arteria interlobar derecha extendiéndose hacia los segmentos basales anterior, lateral y posterior. A izquierda se aprecian también defectos de llene en segmentos ápico posterior y lingular inferior, en la rama lobar inferior izquierda y que posteriormente se extiende hacia los segmentos basales anteromedial, lateral y posterior. Defecto de llene en rama subsegmentaria del segmento superior del lóbulo inferior izquierdo. Corazón de tamaño conservado, con relación VD / VI mayor de 1. Tronco de la arteria pulmonar dilatado, mide 31 mm a nivel de la bifurcación. Aorta torácica de calibre normal en todos sus segmentos y sin alteraciones parietales significativas. Troncos vasculares supraaórticos elongados. Pericardio fino, sin derrame. No se observa derrame pleural. Árbol traqueobronquial principal permeable. No identifico focos de condensación ni nódulos pulmonares sospechosos. Bandas atelectásicas basales posteriores. Linfonodos mediastínicos de tamaño normal. Esqueleto torácico sin lesiones agresivas.

Impresión diagnóstica:
Tromboembolismo pulmonar agudo de ramas lobares y segmentarias bilaterales, con alta carga embólica y signos tomográficos que sugieren sobrecarga ventricular derecha. Dilatación del tronco de la arteria pulmonar.